Descripción de hallazgos: Examen técnicamente adecuado, con buena opacificación de la arteria pulmonar y sus ramas. No se observan defectos de llene en el árbol arterial pulmonar compatibles con trombos. Tronco de la arteria pulmonar de 27 mm de diámetro. Corazón aumentado de tamaño, con relación VD/VI < 1. Pequeñas calcificaciones en válvula aortica y mitral. Grandes vasos mediastínicos sin alteraciones. Placas ateromatosas calcificadas en arco y porción descendente de la aorta, y arteria coronaria izquierda. No se observan linfonodos mediastínicos aumentados de tamaño. Linfonodos cervicales de hasta 11mm en su eje mayor. Leve derrame pericárdico. Derrame laminar izquierdo. Árbol traqueo-bronquial principal permeable. Se observa aumento de opacidades en vidrio esmerilado difuso bilateral que configura patrón en mosaico y de las opacidades reticulares periféricas bilaterales principalmente en lóbulos inferiores, las cuales se asocian a bronquiolectasias y bronquiectasias por tracción de similar distribución que estudio previo. No se observa panal. Han aparecido focos de condensación parcheados bilaterales de predominio en lóbulo inferior derecho. Esqueleto torácico sin lesiones traumáticas ni infiltrativas evidentes.
Impresión diagnóstica: Examen sin evidencias de tromboembolismo pulmonar. Focos de condensación parcheados bilaterales, que pueden ser de origen inflamatorio- infeccioso. Signos de progresión de enfermedad pulmonar intersticial. Cardiomegalia. Calcificaciones de válvula mitral y aortica. Ateromatosis aortica- coronaria. Derrame pleural laminar izquierdo. Leve derrame pericárdico.